Hallazgos:
Se logra adecuado contraste a nivel de arteria pulmonar y ramas segmentarias. No se observan defectos de llene sugerentes de trombos. Arteria pulmonar a nivel de la bifurcación de calibre normal. Corazon aumentado de tamaño sin desviación de septo. Árbol tráqueo-bronquial principal permeable. Grandes vasos mediastínicos de trayecto y calibre normal. Ateromatosis calcificada aorto coronaria y de vasos supra aorticos. Condensación atelectásica bibasal mayor a izquierda. Moderado derrame pleural bilateral mayor a izquierda. No se observa linfonodos mediastínicos aumentados de tamaño. Esqueleto torácico sin lesiones destructivas. Extenso edema del tejido celular sub cutáneo.

Impresión:
Examen negativo para tromboembolismo pulmonar. Moderado derrame pleural bilateral mayor a derecha asociada a condensaciones atelectásicas bibasales. Ateromatosis calcificada aorto coronaria y de vasos supra aorticos.